Hallazgos:
Examen técnicamente adecuado, con buena opacificación de la arteria pulmonar y sus ramas. Defectos de llene central segmentarios para el lóbulo superior e inferior izquierdo y subsegmentario basal posterior del lóbulo inferior derecho compatibles con trombos. Tronco de la arteria pulmonar de calibre aumentado, mide 33 mm de diámetro. Cámaras cardiacas de tamaño conservado, con relación VD/VI < 1. Aorta de trayecto y calibre normal. No se observan linfonodos mediastínicos aumentados de tamaño. Derrame pleural izquierdo, laminar. Pericardio sin alteraciones. Árbol traqueo-bronquial principal permeable. Nódulo con cavitación central de 18 mm ubicado en segmento apical del lóbulo inferior derecho. Atelectasias bibasales. Esqueleto torácico sin lesiones traumáticas ni infiltrativas evidentes. Hernia hiatal.

Impresión diagnóstica:
Signos de tromboembolismo pulmonar agudo bilateral, sin signos de sobrecarga del VD. Dilatación del tronco de la arteria pulmonar, lo que puede estar en contexto de hipertensión pulmonar. Nódulo cavitado en el lóbulo inferior derecho, que puede ser de origen inflamatorio - infeccioso. Derrame pleural izquierdo, laminar. Hernia hiatal.